Tomografía computada de tórax

Antecedentes clínicos:
Neumonía aspirativa.

Descripción de hallazgos:
Tubo traqueal bien situado. Sobre distensión del canal. Ascenso del hemidiafragma derecho. Condensación ni atelectasia en el lóbulo inferior derecho con broncograma aéreo. Atelectasia basal izquierda. No se observan nódulos sospechosos. Leves cambios cicatriciales apicales bilaterales. Aorta torácica de arteria pulmonar de calibre conservado. Aterosclerosis aórtica. Corazón de tamaño normal. No se observan adenopatías mediastínicas o hiliares. Dilatación de arterias bronquiales. Glándula tiroides con nódulo en su espesor, algunas de ellas calcificado. Osteopenia y fracturas por aplastamiento cuerpos vertebrales dorsales. Lesión lítica del cuerpo vertebral de T10.

Impresión:
Condensación y atelectasia en el lóbulo inferior derecho. Lesión lítica del cuerpo vertebral de T10 y fracturas por aplastamiento.